TC DE TÓRAX

ANTECEDENTES:
Neoplasia gástrica operada. Se compara con tomografía del 3 de abril de 2019.

DESCRIPCIÓN DE HALLAZGOS:
Vía aérea permeable. Secreciones bronquiales. No se observan focos de condensación. Ha aparecido un nódulo de 4 mm en el segmento anterior del lóbulo superior derecho (imagen 236), de contorno bien delimitado. Los pequeños nódulos descritos previamente no presentan cambios, algunas de ellos calcificados. Atelectasia lineales basales izquierdas sin variaciones. Aorta y arteria pulmonar de calibre conservado. Corazón normal. Linfonodos hiliares y mediastínicos de tamaño normal. Estructura ósea sin lesiones.

IMPRESIÓN:
Aparición de un nódulo en lóbulo inferior derecho. Resto del estudio sin cambios.